TC DE TÓRAX

HALLAZGOS:
Árbol tráqueo-bronquial principal permeable. No se observa imágenes de condensación. Bandas atelectásicas lingulares. No se observa derrame pleural ni neumotórax. Presencia de tejido adiposo extrapleural en ambos senos costofrenicos, pero francamente mayor a derecha, lo que puede ser debido a hernia diafragmática posterior (Bordalech) o lipomatosis. Grandes vasos mediastínicos de trayecto y calibre normales. Corazón de tamaño normal. No se observa linfonodos mediastínicos aumentados de tamaño.

IMPRESIÓN DIAGNÓSTICA:
Tejido adiposo extrapleural en senos costofrenicos mayor a derecha, sin significado patológico